Informe de TC de tórax

Antecedentes clínicos:
Control de nódulos pulmonares bilaterales, el mayor língula. Se dispone examen previo 16-6-18 para comparar.

Descripción de hallazgos:
Vía aérea principal permeable. Se observan secreciones bronquiales bilaterales no obstructivas. No se observa imágenes de condensación pulmonar. Nódulos pulmonares sólidos bilaterales, el mayor en la língula de 6 mm, todos sin variaciones. No se observa nuevos nódulos pulmonares. Pericardio fino. Corazón de tamaño normal. Superficies pleurales sin alteraciones. Grandes vasos mediastínicos de trayecto y calibre normales. Tronco de la arteria pulmonar mide 26 mm de diámetro. Ateromatosis calcificada aorto - coronaria. No se observa linfonodos mediastínicos aumentada tamaño. Acuñamiento del cuerpo vertebral de T6 y T12, el de T6 no presente en examen previo. No se observa otras lesiones óseas traumáticas ni destructivas en esqueleto torácico. Tiroides aumentada tamaño.

Impresión diagnóstica:
Nódulos pulmonares sólidos permanecen estables respecto a estudio previo. Ateromatosis aórtica y coronaria. Fracturas por acuñamiento de los cuerpos vertebrales de T6 y T12. Bocio difuso.